Hallazgos: Tráquea y bronquios principales permeables, de calibre conservado. Persiste derrame pleural izquierdo, de moderada cuantía, con áreas encapsuladas y presencia de burbuja de aire. Mantiene engrosamiento pleural difuso del hemitórax izquierdo, que mide hasta 12, predominantemente en la base y asociado a bandas hiperdensas en los ápices que pueden corresponder a material de Pleurodesis. Parénquima pulmonar disminuido de volumen a izquierda, secundario a derrame pleural, no identificándose imágenes de condensación ni nódulos pulmonares. Grandes vasos de trayecto conservado. La aorta ascendente mide 32 mm. y la descendente mide 26 mm. El tronco de la arteria pulmonar mide 29 mm. Se observa defecto de llene en arterias para el lóbulo inferior inferior derecho y en arteria subsegmentaria del LSD. No se identifican signos de sobrecarga ventricular derecha. Persisten adenopatías subcarinales de 13 y 12 mm., de centro necrótico, y a su vez, otra adenopatía paracardíaca izquierda que mide 13 mm., sin cambios con respecto al examen previo. Corazón de tamaño conservado. No se observan alteraciones en el pericardio.
Impresión: Tromboembolismo pulmonar sin signos de sobrecarga derecha. Persiste engrosamiento pleural asociado a adenopatías, que puede corresponder a origen neoplásico o a tuberculosis. Derrame pleural izquierdo encapsulado, sin cambios.